TOMOGRAFÍA COMPUTADA DE TÓRAX
HALLAZGOS: Árbol traqueo-bronquial principal permeable. Pulmones adecuadamente insuflados, con múltiples densidades bilaterales en vidrio esmerilado de distribución parcheada peribroncovascular, con respeto relativo de la periferia pulmonar. No se observan nódulos sospechosos. Superficies pleurales y pericardio sin alteraciones. Corazón de tamaño normal. Grandes vasos mediastínicos de trayecto y calibre normales. Se observan algunos linfonodos mediastínicos aumentados de tamaño, midiendo hasta 14mm a nivel subcarinal. Esqueleto torácico sin lesiones.
IMPRESIÓN: Hallazgos sugerentes de compromiso inflamatorio-infeccioso difuso. Considerar como primera posibilidad infección por P. Jirovecii.